DESCRIPCIÓN DE HALLAZGOS:
Árbol traqueobronquial principal permeable. Leve engrosamiento difuso de las paredes bronquiales, inespecífico. Se ha resuelto el derrame pleural bilateral y las atelectasias subsegmentarias bilaterales en las porciones decúbito persistiendo atelectasia subsegmentaria basal izquierda. Se ha hecho evidente un nódulo pulmonar sólido de 9 mm en el segmento basal medial del LID (imagen 196), en el que dicho segmento pulmonar se encontraba colapsado. El resto los nódulos pulmonares en seguimiento impresionan de similar tamaño. A modo ejemplo el nódulo de mayor tamaño, ubicado en el segmento lateral del LII, continúa midiendo 13 mm (imagen 203). Pericardio sin alteraciones. Corazón de tamaño conservado. Pequeñas calcificaciones en arteria descendente anterior. Grandes vasos mediastínicos de trayecto normal. La arteria pulmonar presenta un diámetro en el límite superior de la normalidad. Linfonodos mediastínicos de tamaño conservado. No se observan lesiones traumáticas ni destructivas. Cambios degenerativos de la columna dorsal. Glándula tiroides aumentada de tamaño con un nódulo a izquierda de 7 mm.

IMPRESIÓN:
Nódulos pulmonares compatibles con implante, aquellos que es posible comparar permanecen de tamaño estable, pero existe algunos que se encontraban en pulmón previamente atelectásico (no evaluables). Leve ateromatosis coronaria. Bocio.